Hallazgos:
Árbol traqueo-bronquial principal permeable. No se observan focos de condensación. Pequeños nódulos pulmonares sólidos de hasta 3 mm en el lóbulo superior derecho, sin cambios con respecto a estudio previo. No han aparecido nuevos nódulos. Enfisema paraseptal apical bilateral, sin cambios. Superficie pleural y pericardio sin alteraciones. Corazón de tamaño conservado. Grandes vasos mediastínicos de calibre y trayecto normal. Reservorio de quimioterapia en hemitórax izquierdo con catéter venoso con extremo distal en tronco venoso braquiocefálico izquierdo. No se observan linfonodos mediastínicos aumentados de tamaño. Esqueleto torácico sin lesiones traumáticas ni sustitutivas.

Impresión diagnóstica:
Pequeños nódulos pulmonares derechos estables. Enfisema pulmonar.